Hallazgos:
Árbol tráqueo-bronquial principal permeable. Pulmones bien insuflados. Se observan opacidades nodulares bilaterales en el LSD y LII de hasta 7 mm. Granuloma calcificado en el LII. Grandes vasos de trayecto normal. La aorta ascendente mide 35 mm y la descendente 27 mm. El tronco de la arteria pulmonar mide 23 mm. Corazón de tamaño normal. Pericardio sin alteraciones. Linfonodos mediastínicos, hiliares y parietales normales. Se observa un nódulo hipodenso en el lóbulo tiroideo izquierdo, que mide 8 mm.

Impresión diagnóstica:
Opacidades nodulares bilaterales de naturaleza indeterminada. Nódulo tiroideo izquierdo.